TC DE TÓRAX

HALLAZGOS:
Tráquea y bronquios principales permeables. Pulmones bien insuflados, sin imágenes de condensación ni nódulos sospechosos. Pequeño nódulo calcificado en lóbulo superior izquierdo, benigno. Leve enfisema paraseptal en lóbulo superior derecho. Superficies pleurales y pericardio sin alteraciones. Corazón de tamaño normal. Grandes vasos mediastínicos de trayecto y calibre conservado. No se observa linfonodos mediastínicos mayores de 10 mm. No se identifica lesiones óseas traumáticas o destructivas. Lesión esclerótica de 4 mm en cuerpo de novena vértebra dorsal, con aspecto de foco de enostosis.

IMPRESIÓN DIAGNÓSTICA:
Leve enfisema pulmonar.